Hallazgos: Examen técnicamente adecuado, con buena opacificación de la arteria pulmonar y sus ramas. No se observan defectos de llene en el árbol arterial pulmonar compatibles con trombos. Tronco de la arteria pulmonar de 20 mm de diámetro. Cámaras cardiacas de tamaño conservado, con relación VD/VI < 1. Grandes vasos mediastínicos sin alteraciones. No se observan linfonodos mediastínicos aumentados de tamaño. Superficies pleurales y pericardio sin alteraciones. Nódulo de 4 mm en el segmento anteromedial del LII, de 3 mm en el segmento anterior del LSI. Nódulo de base pleural, de 4 mm en el segmento apical del LSD, con asepcto de linfonodo intrapulmonar. Árbol traqueo-bronquial principal permeable. Pulmones sin imágenes de condensación. Esqueleto torácico sin lesiones traumáticas ni infiltrativas evidentes.
Impresión diagnóstica: Examen sin evidencias de tromboembolismo pulmonar. Nódulos pulmonares izquierdos de naturaleza indeterminada.